DESCRIPCIÓN DE HALLAZGOS: Tráquea y bronquios principales permeables. Ocupación por material hipodenso de los bronquios segmentarios del lóbulo inferior izquierdo. Atelectasia parcial de los lóbulos inferiores, a derecha asociada a consolidación. Aorta torácica de paredes calcificadas, calibre normal. Corazón aumentado de tamaño. Extensa calcificación coronaria. Derrame pleural bilateral de leve cuantía. No observo derrame pericárdico. Sonda enteral por esófago torácico con extremo distal dirigido al abdomen.
IMPRESIÓN: Condensación atelectásica de los lóbulos inferiores. Derrame pleural laminar bilateral. Extensa ateromatosis aortocoronaria. Cardiomegalia leve.